TC de tórax
Descripción de hallazgos: Aorta torácica de trayecto y calibre normales. Los troncos supraaórticos presentan engrosamiento parietal difuso y tenues cambios inflamatorios del tejido adiposo adyacente, la arteria innominada y ambas carótidas, que no estaban presentes en estudio previo. Leve estenosis de la arteria subclavia derecha distal, sin cambios significativos. Leve estenosis de la subclavia distal y axilar izquierdas, no evidente en estudio previo. Tronco de la arteria pulmonar de calibre normal, permeables, sin alteraciones parietales. Corazón de tamaño normal. No se observa derrame pleural. Pericardio sin alteraciones. No se observa linfonodos mediastínicos aumentados de tamaño. Árbol tráqueo-bronquial principal permeable. No se observa focos de condensación ni nódulos de aspecto sospechoso. Esqueleto torácico sin lesiones traumáticas ni infiltrativas evidentes.
Impresión: Cambios inflamatorios de troncos supraaórticos y leve estenosis axilar subclavia izquierda que no eran evidentes en estudio previo, y sugieren enfermedad activa. Leve estenosis subclavia distal derecha, sin cambios significativos.